TC DE TÓRAX
HALLAZGOS: En el territorio alveolar pulmonar se observan defectos de llene en arterias segmentarias del lóbulo superior derecho y lóbulo inferior izquierdo compatibles con tromboembolismo. El tronco de la arteria pulmonar principal mide 42 mm. Corazón aumentado globalmente de tamaño. La relación ventrículo derecho-ventrículo izquierdo es menor de 1. No se observan evidentes imágenes de trombos intracavitarios. Aorta torácica de trayecto y calibre normal con placas de ateroma. Linfonodos hiliares y mediastínicos de tamaño normal. Tráquea y bronquios permeables, de calibre conservado. Secreciones en la tráquea. Condensación y atelectasia en ambos lóbulos inferiores mayor a derecha que al menos en parte pueden corresponder a infartos o hemorragia. Leve derrame pleural bilateral. Quistes hepáticos.
IMPRESIÓN DIAGNÓSTICA: Hallazgos compatibles con tromboembolismo pulmonar. Cardiomegalia. Signos de hipertensión pulmonar. Focos de condensación en los lóbulos inferiores que pueden corresponder a infarto-hemorragia. Leve derrame pleural bilateral.